Descripción de hallazgos:
Árbol tráqueo-bronquial principal permeable. Grandes vasos mediastínicos de trayecto y calibre normal. Nódulo pulmonar sólido en el segmento lateral del lóbulo medio, que mide 11 mm y presenta algunos bordes irregulares, sin calcificaciones y con aparente vaso aferente. Pequeños opacidades parenquimatosas periféricas basales izquierdas con un discreto halo en vidrio esmerilado. No se observa derrame pleural ni neumotórax. No se observa linfonodos mediastínicos aumentados de tamaño. Corazón de tamaño normal.

Impresión diagnóstica:
Pequeñas opacidades parenquimatosas periféricas en el LII que dado el contexto clínico podrían corresponder a discretos focos contusos pulmonares. Nódulo sólido en LM, se sugiere correlacionar con contexto clínico y controlar.